TC DE TÓRAX
HALLAZGOS: Árbol traqueobronquial principal permeable. Opacidades pulmonares bilaterales en vidrio esmerilado, que compromete todo los lóbulos pulmonares, predominantemente periféricas, algunas de ellas nodulares, asociado a focos de condensación en lóbulos inferiores y bandas pleuroparenquimatosas. No se observa derrame pleural ni pericárdico. Corazón de tamaño normal. Grandes vasos mediastínicos de calibre conservado. No se observan linfonodos mediastínicos mayores de 10 mm. Esqueleto torácico sin lesiones destructivas. Cambio degenerativo de la columna dorsal. Suturas de gastrectomía vertical.
IMPRESIÓN: Neumopatía multifocal con hallazgos altamente sospechosos de neumonía por Covid-19.